Tomografía computada de tórax

Descripción de hallazgos:
Tráquea y bronquios fuentes permeables. Engrosamiento de las paredes bronquiales bilateral, con algunos fenómenos de impactación mucosa en bronquios subsegmentarios apicoposteriores del lóbulo superior izquierdo, con calcificaciones puntiformes y dos pequeños broncoceles. Densidad lineal de aspecto residual en el lóbulo medio. No se observa imágenes de condensación. Fenómenos atelectásicos en los lóbulos inferiores. No se observa derrame pleural ni neumotórax. Vasos mediastínicos de trayecto y calibre conservados, con placas de ateroma parietales calcificadas aórticas. Corazón de tamaño conservado. Calcificaciones en arterias coronarias. Linfonodos mediastínicos de tamaño normal. Hernias diafragmáticas posteriores con contenido adiposo. Pequeñas calcificaciones y lesiones focales hipodensas hepáticas que pueden corresponder a quistes.

Impresión:
Pequeños broncoceles en el lobulo superior izquierdo Ateromatosis cálcica aórtica y de arterias coronarias.